Hallazgos: Árbol tráqueo-bronquial principal permeable. Grandes vasos mediastínicos de trayecto y calibre normal. Placas calcicas a nivel del arco aortico. Pulmones bien insuflados, sin condensaciones, persisten nódulos pulmonares bilaterales de similar morfología y tamaño con respecto a estudio previo. No se observa derrame pleural. No se observa linfonodos mediastínicos aumentados de tamaño. Corazón de tamaño normal. Calcificacion de 8 mm en el segmento V del hígado, con aspecto de granuloma.
Impresión diagnóstica: Control nódulos pulmonares, sin cambios al comparar con estudios previos.